Descripción de hallazgos: Examen técnicamente adecuado, con buena opacificación de la arteria pulmonar y sus ramas. No se observan defectos de llene en el árbol arterial pulmonar compatibles con trombos. Tronco de la arteria pulmonar de 22 mm de diámetro. Cámaras cardiacas con relación VD/VI < 1. Leve dilatación del VI. No se identifica derrame pericárdico. Grandes vasos mediastínicos sin alteraciones. No se observan linfonodos mediastínicos aumentados de tamaño. Leve derrame pleural bilateral, de mayor magnitud a izquierda, en donde se aprecia en situación declive imagen hiperdensa, con densidad aproximada de 64 UH, que impresiona corresponder a contenido hemático. Árbol traqueo-bronquial principal permeable. Leve engrosamiento paredes bronquiales. No se identifican focos de condensación ni nódulos pulmonares sospechosos. No se observa neumotórax. Atelectasias pasivas subsegmentarias bibasales. Esqueleto torácico sin lesiones. Segmentos visibles del abdomen sin alteraciones.
Impresión: Examen sin evidencias de tromboembolismo pulmonar. Signos de leve hemotórax izquierdo. Leve derrame pleural derecho. Leve edema intersticial.